TC de tórax

Hallazgos:
Artefacto de movimiento respiratorio, que degrada la calidad de la imagen. Examen con buena opacificación de la arteria pulmonar y sus ramas. No se observan defectos de llene en el árbol arterial pulmonar. Tronco de la arteria pulmonar de 20 mm de diámetro. Corazón aumentado de tamaño. Relación VD/VI menor a 1. Aorta de calibre normal. Ateromatosis cálcica aórtica, de troncos supraaórticos y de arterias coronarias. Linfonodos supraclaviculares, paratraqueales superiores e inferiores, subaórticos, prevasculares y subcarinales de hasta 12 mm en la región subcarinal e hiliares bilaterales de hasta 8 mm. Árbol traqueo-bronquial principal permeable. Engrosamiento bilateral de las paredes bronquiales y fenómenos de impactación mucosa, especialmente en lóbulos inferiores. Imágenes basales bilaterales de relleno alveolar de mayor cuantía a izquierda y en la periferia del segmento lingular superior. Densidades nodulares centrolobulillares y opacidades en vidrio esmerilado en el lóbulo superior izquierdo. Moderado enfisema centrolobulillar bilateral. No se observa derrame pleural. Vesícula biliar distendida, con un cálculo calcificado de 15 mm.

Impresión:
Examen sin evidencias de tromboembolismo pulmonar. Focos de condensación bibasales y en língula. Linfonodos hiliares y mediastínicos aumentados de tamaño. Moderado enfisema pulmonar. Cardiomegalia. Ateromatosis cálcica de la aorta, troncos supraaórticos y de arterias coronarias. Colelitiasis.